Informe de TC de tórax
Descripción de hallazgos: Artefactos por movimiento respiratorio, lo que limita la evaluación del parénquima pulmonar. Árbol traqueobronquial principal permeable. Leve derrame pleural derecho. Atelectasia del segmento basal anterior del LID. Parénquima pulmonar sin imágenes de condensación. Algunos nódulos pulmonares izquierdos sólidos periféricos menores de 4 mm, de aspecto inespecíficos. (Imágenes 97, 118, 130 y 134) Superficies pleurales sin alteraciones. Corazón aumentado de tamaño normal. Ateromatosis de arterias coronarias . Calcificación gruesa en el anillo de la válvula mitral. Moderado derrame pericárdico con densidad líquida- El tronco de la arteria pulmonar mide 33 mm. Ateromatosis cálcica de la aorta en todos los segmentos visibles y de vasos supraaórticos. No se observa linfonodos mediastínicos aumentados de tamaño. No se aprecia lesiones óseas traumáticas ni destructivas. Cambios degenerativos y calcificación del ligamento longitudinal anterior, ligamento amarillo y ligamento interespinoso. Lesión de estirpe lipomatosa con calcificaciones en la región dorsal izquierda, interno al músculo dorsal ancho.
Impresión: Cardiomegalia. Moderado derrame pericárdico. Derrame pleural derecho leve. Ateromatosis aortocoronaria.